INFORME DE TC DE TÓRAX
HALLAZGOS: Examen técnicamente adecuado, con buena opacificación de la arteria pulmonar y sus ramas. No se observan defectos de llene en la arteria pulmonar y sus ramas compatibles con trombos. Vía aérea principal permeable, con extremo distal de tubo traqueal en el origen del bronquio principal derecho. Aumento del compromiso pulmonar bilateral, caracterizado por leve extensión de la ocupación del espacio aéreo y progresión de áreas de vidrio esmerilado a focos de condensación, particularmente en las regiones posteriores y en los lóbulos inferiores, evidenciándose en estos últimos algunas áreas de organización. Aparición de leve derrame pleural bilateral, mayor a izquierda. Corazón de tamaño normal. No se observa derrame pericárdico. Ateromatosis coronaria. Leve dilatación del tronco de la arteria pulmonar, mide 32 mm. Resto de los grandes vasos mediastínicos de calibre normal. Ateromatosis aórtica. No se identifican adenopatías. No se aprecian lesiones óseas traumáticas ni de características agresivas. Catéteres yugular derecho con extremo distal en vena cava superior, y epicutáneo contralateral con extremo distal en vena innominada. Sonda enteral con extremo distal infradiafragmático. Esteatosis hepática.
IMPRESIÓN: Examen sin evidencia de tromboembolismo pulmonar. Intubación monobronquial derecha. Leve progresión del compromiso pulmonar bilateral, con aparición de algunos signos de organización. Derrame pleural bilateral leve, mayor a izquierda. Resto del estudio sin cambios significativos.